Informe de TC de tórax

ANTECEDENTES CLINICOS: Ca papilar de tiroides. Se observa crecimiento de varios de nódulos preexistentes. No se observa aparición de nuevos nódulos. Secuelas de neumonitis actínica en el lóbulo superior derecho. No se observa linfonodos mediastínicos aumentados de tamaño. Cámaras cardíacas de tamaño normal. Hernia hiatal.

Impresión:
Aumento de tamaño de los nódulos pulmonares bilaterales con crecimiento de algunos de ellos en relación a control previo de Marzo del 2010.